TOMOGRAFÍA COMPUTADA DE TÓRAX

DESCRIPCIÓN DE HALLAZGOS:
Examen técnicamente adecuado, con buena opacificación de la arteria pulmonar y sus ramas. Defectos de llene centrales subsegmentarios lateral del lóbulo medio, lóbulo inferior derecho y basal anteromedial del lóbulo inferior izquierdo, compatibles con trombos. El tronco de la arteria pulmonar mide 29 mm. Cámaras cardíacas de tamaño conservado, con relación VD/ VI menor a 1. Restantes vasos mediastínicos de trayecto y calibre normales. No se observa linfonodos mediastínicos aumentados de tamaño. Superficies pleurales pericardio sin alteraciones. Árbol traqueobronquial principal permeable. Traqueocele posterolateral derecho. No se observa focos de condensación ni nódulos sospechosos. Atelectasias subsegmentarias posteriores en el lóbulo superior derecho. Esqueleto torácico sin lesiones traumáticas ni destructivas. Imágenes escleróticas en el tercer arco costal anterior derecho, sugerentes de focos de enostosis.

IMPRESIÓN:
Hallazgos compatibles con tromboembolismo pulmonar subsegmentario bilateral, sin signos de sobrecarga del VD.